Informe de TC de tórax
Hallazgos: Árbol tráqueo-bronquial principal permeable. Grandes vasos mediastínicos de trayecto normal. Vena ácigos aumentada de calibre mide hasta 13 mm. Pulmones bien insuflados, sin imágenes de condensación. Múltiples nódulos de distintos tamaños en ambos campos pulmonares, más abundantes a derecha, el mas grande mide 6 mm, en el LM. Leve derrame pleural derecho, asociado con atelectasia pasiva. No se observa linfonodos mediastínicos aumentados de tamaño. Corazón de tamaño normal. Cambios degenerativos de columna dorsal.
Impresión: Leve derrame pleural derecho. Nódulos pulmonares bilaterales multiples, plantean implantes secundarios o granulomas. Vena ácigos aumentada de calibre.